Hallazgos:
Traquea permeable. Persisten los nódulos sólidos descritos en estudios previos. El nódulo sólido del segmento apical del LSI presenta mayor cavitación y leve disminución de tamaño, midiendo actualmente 21mm (imagen 41) y antes medía 24 mm. La masa hipodensa del segmento medial del LM, que amputa el bronquio segmentario medial y que antes medía 58 x 53 mm, actualmente mide 62 x 62 mm, presenta algunas áreas cavitadas y su componente distal muestra contornos lobulados, con tabiques que realzan y mide 76 x 49 mm (medía 76 x 32 mm) Se mantienen los nódulos en el segmento inferior de língula y en segmentos basales del LII sin cambios significativos. Un pequeño nódulo del segmento apical del LSD ha crecido de 1 a 3 mm. No han aparecido nuevos nódulos Corazón de tamaño normal. Pericardio sin alteraciones. Grandes vasos mediastínicos de trayecto y calibre normales. El tronco de la arteria pulmonar mide 28 mm. Linfonodo paratraqueal inferior derecho hipodenso, de 11 mm, posiblemente necrótico. El esqueleto torácico no muestra lesiones de aspecto agresivo.

Impresión:
Masa y nódulos pulmonares compatibles con implantes secundarios, algunos de mayor tamaño que en estudio anterior. Adenopatía paratraqueal inferior derecha.